Informe de TC de tórax
Descripción de hallazgos: Árbol traqueo-bronquial principal permeable. Pulmones adecuadamente insuflados. Enfermedad pulmonar difusa caracterizada por presencia de infiltrados intersticiales reticulares difusos, asociado a algunas bronquiectasias por tracción, con un predominio cortical y basal. Asociado a bronquiectasias y bronquiolectasias. No se visualizan imágenes de condensación. Disminución de volumen y bronquiectasias cilindricas agrupadas en el LSI, de aspecto cicatrizal. Múltiples linfonodos paratraqueales derechos, hiliares bilaterales y subcarinales, estos últimos aumentado de tamaño. Corazón de tamaño normal. Pericardio sin alteraciones. Grandes vasos mediastínicos de trayecto y calibre normal. Ateromatosis calcificada de las arterias aorta y coronarias. Leves cambios degenerativos de la columna dorsal.
Impresión: Enfermedad pulmonar difusa fibrosa con patrón de posible UIP. Cambios cicatrizales del LSI. Ateromatosis calcificada aortocoronaria.